Hallazgos: Examen técnicamente adecuado, con buena opacificación de la arteria pulmonar y sus ramas. No se observan defectos de llene en las ramas de la arteria pulmonar compatibles con trombos. Tronco de la arteria pulmonar de 23 mm de diámetro. Corazón de tamaño aumentado, con relación VD/VI < 1. Pequeña cantidad líquido pericárdico. Grandes vasos mediastínicos de trayecto y calibre normal. Ateromatosis calcificada aórtica. No es posible evaluar adecuadamente vasos supraaórticos debido a artefacto de endurecimiento del haz. Linfonodos subaórtico de 12 mm. Leve derrame pleural bilateral con extensión intracisural, de predominio derecho. Tráquea y bronquios principales permeables. Atelectasias subsegmentarias bilaterales de predominio basal. No se observa imágenes de condensación ni nódulos mayores de 5 mm. Engrosamiento septal liso bilateral asociado a áreas de vidrio esmerilado y engrosamiento peribroncovascular de predominio central, hallazgos sugerentes de congestión vascular. Esqueleto torácico sin lesiones traumáticas ni infiltrativas evidentes. Marcapasos en región clavicular izquierda, con cable continuo y electrodo en ventrículo derecho. Reflujo del medio contraste a las venas hepáticas.
Impresión: Examen sin evidencia de tromboembolismo pulmonar. Corazón aumentado de tamaño. Signos de congestión vascular en el parénquima pulmonar. Atelectasias subsegmentarias bilaterales. Leve derrame pleural bilateral.